TC de tórax

Hallazgos:
Árbol traqueo bronquial principal permeable. Pulmones adecuadamente insuflados, sin imagen de condensación ni nódulos. Pequeñas bulas subpleurales biapicales. Superficies pleurales sin alteraciones. Corazón de tamaño normal. Pericardio sin alteraciones. Grandes vasos mediastínicos de trayecto y calibre conservado. No se observan linfonodos mediastínicos aumentados de tamaño. Esqueleto torácico sin alteraciones.

Impresión:
Examen sin evidencia de diseminación torácica .